Descripción de hallazgos:
Árbol traqueo-bronquial principal permeable. Pulmones sin imágenes de condensación. No se observan nódulos mayores de 4mm Derrame pleural bilateral leve, mayor a izquierda. Pequeña atelectasia pasiva adyacente a derrame izquierdo. Pericardio sin alteraciones. Aumento de tamaño de la aurícula izquierda. Ateromatosis aortica, de troncos supra aórticos, coronarias y del anillo mitral. Grandes vasos mediastínicos de trayecto y calibre normales. No se observan linfonodos mediastínicos aumentados de tamaño. Lóbulo tiroideo derecho aumentado de tamaño, no se visualiza lóbulo izquierdo. Nódulos tiroideos derechos. Signos de espondilosis dorsal. Calcificación de ligamento longitudinal anterior en columna dorsal media y baja.

Impresión:
Derrame pleural leve bilateral. Crecimiento auricular izquierdo. Ateromatosis aortica, coronaria y de troncos supraaorticos